INFORME DE TC DE TÓRAX

HALLAZGOS:
Árbol traqueo-bronquial principal permeable. Enfermedad intersticial pulmonar difusa caracterizada por retículo y vidrio esmerilado, asociados a bronquiolectasias por tracción, con gradiente apico-basal y de predominio periférico. No se observa panal. No se observan imágenes de condensación ni nódulos sospechosos. Superficies pleurales y pericardio sin alteraciones. Corazón de tamaño normal. Ateromatosis coronaria calcificada. Grandes vasos mediastínicos de trayecto y calibre normales. Ateromatosis aortica calcificada. No se observan linfonodos mediastínicos mayores de 10 mm Esqueleto torácico sin lesiones traumáticas ni infiltrativas evidentes.

IMPRESIÓN:
Enfermedad pulmonar intersticial difusa con elementos de fibrosis, con patrón de posible UIP. Ateromatosis aortica y coronaria calcificada.